TC de tórax

Hallazgos:
Árbol traqueo bronquial principal permeable. Parénquima pulmonar de estructura normal, sin focos de condensación ni nódulos. Granuloma calcificado de 3 mm en segmento superior de LII. Opacidad nodular en vidrio esmerilado en el LSI de 10 mm, posiblemente inflamatoria. Superficies pleurales sin alteraciones. No se observa derrame pleural. Grandes vasos mediastínicos de calibre normal. Corazón de tamaño normal. Pericardio sin alteraciones. Linfonodos mediastínicos de tamaño normal. Esqueleto toráxico sin alteraciones.

Impresión:
Opacidad nodular en vidrio esmerilado apical izquierda posiblemente inflamatoria. Se sugiere control.